Tomografía computada de tórax

Hallazgos:
Árbol traqueo-bronquial principal permeable. Pulmones sin imágenes de condensación ni nódulos. Atelectasias subsegmentarias en la base izquierda. Algunas bandas fibrosas pleurales apicales bilaterales, mayor a derecha. No se observa derrame pleural. Superficies pleurales y pericardio sin alteraciones. Grandes vasos mediastínicos permeables, de calibre normal. No se observan linfonodos mediastínicos aumentados de tamaño. Esqueleto torácico sin lesiones.

Impresión:
Examen sin hallazgos sugerentes de diseminación en el tórax.